Informe de TC de tórax
Hallazgos: Tráquea y bronquios permeables, de calibre normal. Parénquima pulmonar de estructura conservada, sin focos de condensación ni nódulos. No se observan hallazgos sugerentes de una infección micro-bacteriana pulmonar. Grandes vasos de trayecto y calibre normal. Calcificaciones parietales aórticas. Corazón de tamaño normal. Linfonodos mediastínicos e hiliares normales.
Impresión: Sin hallazgos sugerentes de enfermedad micro-bacteriana. Arterosclerosis aórtica.